TOMOGRAFÍA COMPUTADA DE TÓRAX
DESCRIPCIÓN DE HALLAZGOS: Árbol tráqueo-bronquial principal permeable. La distancia entre el cuerpo del esternon y pericardio es de aproximadamente 13 mm. En el tercio inferior del esternón, la distancia se reduce a 1 mm. Grandes vasos mediastínicos de trayecto y calibre normal. Banda densa de aspecto cicatricial en el vértice del lobulo superior derecho. Nódulo adyacente a la cisura menor de 3 mm. Nódulo de 2 mm en el segmento anterior del lóbulo inferior derecho. Nódulo calcificado en el segmento anterior del lóbulo superior derecho. Enfisema paraseptal y centrolobulillar leve. Banda atelectásica basal izquierda. No se observa derrame pleural. No se observa linfonodos mediastínicos aumentados de tamaño. Corazón de tamaño normal. Aorta, arteria subclavia izquierda y coronarias con calcificaciones parietales Calcificación del anillo de la válvula mitral